Descripción de hallazgos: Examen técnicamente adecuado, con buena opacificación de la arteria pulmonar y sus ramas. No se observan defectos de llene en el árbol arterial pulmonar compatibles con trombos. Tronco de la arteria pulmonar mide 28 mm de diámetro. Cámaras cardíacas de tamaño conservado, con relación VD/VI <1. Grandes vasos mediastínicos de trayecto y calibre normales. Ateromatosis calcificada aórtica. Calcificación coronaria. No se observa linfonodos mediastínicos aumentados de tamaño. Superficies pleurales y pericardio sin alteraciones. Árbol traqueo bronquial principal permeable. Examen pulmonar limitado por artefactos de movimiento respiratorio. No se identifica focos de condensación ni nódulos sospechosos. Atelectasias bibasales. Mínimo enfisema centrolobulillar en lóbulo superior derecho. Resto del examen sin variación.
Impresión: Examen sin evidencias de tromboembolismo pulmonar. Atelectasias bibasales. Ateromatosis aortocoronaria.